Tomografía computada de tórax

Descripción de hallazgos:
Examen limitado por artefacto de movimiento respiratorio y estudio en espiración. Vía aérea principal permeable. Tubo traqueal con extremo a aproximadamente 33 mm de la carina. Ascenso del hemidiafragma izquierdo. Condensación y atelectasia de los lóbulos inferiores. Derrame pleural bilateral leve a moderado. No se observa neumotórax. Grandes vasos mediastínicos de calibre y trayecto conservados. Catéter central derecho con extremo insinuado en aurícula derecha. Corazón de tamaño normal. No se observa derrame pericárdico. Linfonodos mediastínicos de tamaño normal. Sonda enteral con extremo infradiafragmático.

Impresión:
Condensación y atelectasia de los lóbulos inferiores. Derrame pleural bilateral.